HALLAZGOS:
Árbol traqueo-bronquial principal permeable. Progresión del compromiso intersticial difuso, con mayor extensión de las áreas de vidrio esmerilado y aparición de retículo subpleural de predominio en lóbulos inferiores, LM, língula y segmento posterior del LSD, así pequeños focos de condensación subpleurales de predominio en lóbulos superiores, todos asociados a bronquietasias y bronquielectasias por tracción que también son de mayor magnitud. Los hallazgos tienden a comprometer de manera homogénea los segmentos medio-inferiores. No se observa panalización categórica. Han aparecido algunos quistes aéreos bilaterales, el mayor en el segmento lateral del lóbulo medio de hasta 23 mm de diámetro. Leve enfisema centrilobulillar y paraseptal. No se observan nódulos sospechosos. Superficies pleurales sin alteraciones. Corazón de tamaño normal. Leve derrame pericárdico. Grandes vasos mediastínicos de trayecto y calibre normales. Tronco de la arteria pulmonar mide 28 mm. Adenopatías prevasculares, paraaórticas, paratraqueales, subcarinales e hiliares de hasta 13 mm, y axilares bilaterales de hasta 16 mm. Linfonodos cervicales bajos bilaterales prominentes, hasta 8 mm en eje menor. Pequeña hernia hiatal por deslizamiento. Esófago de calibre normal. Vesícula biliar moderadamente distendida, con cálculos en su interior. Esqueleto torácico sin lesiones de aspecto agresivo. Fractura antigua del quinto arco costal derecho.

IMPRESIÓN:
Enfermedad intersticial difusa con patrón sugerente de NSIP fibrosa. Leve enfisema pulmonar. Adenopatias mediastínicas, hiliares y axilares bilarerales. Leve derrame pericárdico. Hernia hiatal. Colecistolitiasis.